Informe de TC de tórax
Hallazgos: Árbol traqueo bronquial permeable. No se identifican focos de condensación ni nódulos de aspecto sospechoso. Opacidades lineales y reticulares periféricas en los lóbulos inferiores, asociadas, aisladas bronquiolectasias por tracción, que persisten en adquisición en prono. No se observa panal. Superficie pleural y pericardio sin alteraciones. Corazón de tamaño normal. Ateromatosis coronaria. Cambios de cirugía de revascularización miocárdica. Grandes vasos mediastínicos de trayecto y calibre normal. El tronco de la arteria pulmonar mide 25 mm. Placas de ateroma de predominio hipodenso aórticas. No observo linfonodos mediastínicos mayores 10 mm. Esqueleto torácico sin lesiones destructivas. Espondilosis dorsal. Alambres de esternotomía continuos y electrodos epicárdicos.
Impresión diagnóstica: Estudio sin evidencia de diseminación torácica de primario conocido. Signos de enfermedad pulmonar intersticial, con escasos elementos de fibrosis, con patrón indeterminado. Ateromatosis coronaria y aórtica.